Descripción de hallazgos: La masa del lóbulo superior derecho ha disminuido de tamaño, actualmente mide 3 x 1,8 cm. Nódulo satélite de 1,5 x 1cm. La segunda masa ubicada en el segmento anterior del lóbulo superior derecho, con calcificaciones, persiste de similar tamaño y característica que en estudios previos, actualmente mide 3,8 x 2,2 cm. No observo nuevos nódulos o masas. Persisten nódulos parcialmente calcificados en lóbulo superior izquierdo, comprometiendo segmento anterior y ápico posterior y nódulo de similares características sub pleurales en segmento basal posterior de lóbulo inferior izquierdo, que probablemente correspondan a granulomas calcificados. No observo derrame pleural ni neumotórax.. No observo adenopatías mediastínicas mayores de 10mm. Árbol tráqueo-bronquial principal permeable. Abundante enfisema paraseptal con formación de bulas en lóbulos superiores. Aorta y arteria pulmonar de calibre normal. Corazón de tamaño normal. No hay derrame, ni engrosamiento del pericardio.
Impresión: Control de lesión neoplásica broncogénica, con disminución de tamaño de la lesión primaria con respecto al estudio previo. Enfisema pulmonar.